INFORME DE TC DE TÓRAX
HALLAZGOS: Árbol traqueo-bronquial principal permeable. No se observan imágenes de condensación ni nódulos pulmonares de aspecto sospechoso. Nódulo sólido de 5 mm en língula, de morfología poligonal, que puede corresponder a un linfonodo intrapulmonar. Superficies pleurales y pericardio sin alteraciones. Corazón de tamaño normal. Grandes vasos mediastínicos de trayecto y calibre normales. Aorta torácica algo elongada, de calibre normal. Linfonodos traqueales superiores e inferiores bilaterales, de hasta 9 mm. Pequeñas adenopatías hiliares bilaterales y paratraqueal inferior izquierda de hasta 12 mm. Numerosos linfonodos cervicales bajos y axilares bilaterales de tamaño conservado. Esqueleto torácico sin lesiones agresivas evidentes. Pequeña hernia por deslizamiento.
IMPRESIÓN DIAGNÓSTICA: Pequeñas adenopatías mediastínicas, inespecíficas. Numerosos linfonodos axilares y cervicales bajos, de tamaño dentro límites normales.